Hallazgos: Persiste defecto de llene alargado, compatible con trombo, en la vena braquiocefálica derecha, vena cava superior y aurícula derecha, ya visualizado en examen previo. Restantes grandes vasos mediastínicos sin alteraciones. Corazón de tamaño normal, pericardio sin alteraciones Árbol tráqueo-bronquial principal permeable. Se observan múltiples focos de condensación bilaterales, algunos cavitados, de mayor tamaño que en examen previo. Aumento del derrame pleural bilateral, asociado a atelectasia de los segmentos basales posteriores. Linfonodos mediastínicos de tamaño normal. Adenopatías axilares bilaterales de hasta 14 mm, sin cambios respecto a examen previo.
Impresión: Control de endocarditis infecciosa en tratamiento. Trombo a nivel de vena braquiocefálica derecha, vena cava superior y aurícula derecha, sin cambios significativos respecto a examen previo. Múltiples focos de condensación bilaterales, algunos cavitados, compatibles con embolias sépticas, de mayor tamaño que en examen previo. Derrame pleural bilateral, de mayor cuantía que en examen previo. Resto del examen sin cambios significativos respecto a examen previo.